TC de tórax
Hallazgos: Escaso líquido y burbujas de gas en mediastino anterior en zona quirúrgica. Resección de la vena braquio-cefálica izquierda. Trombo en el lumen de la vena subclavia izquierda. Enfisema subcutáneo en la pared torácica y base cervical. No se observa hematoma supraclavicular izquierdo. Drenaje pleural izquierdo con su extremo superior en el tercio superior. Importante ascenso de la cúpula frénica izquierda. Bandas atelectásicas bilaterales. Pequeño foco de condensación en el lóbulo inferior derecho asociado a derrame pleural deleve a moderada cuantía. El árbol traque-bronquial principal se observa permeable. No se observa linfonodos mediastínicos aumentados de tamaño. Esternotoía media con asas de alambre.